HALLAZGOS: Árbol tráqueo-bronquial principal permeable. Pulmones bien insuflados, sin imágenes de condensación. Múltiples pequeños nódulos bilaterales menores a 4 mm, no han variado en número ni en tamaño. No se observa derrame pleural. Grandes vasos mediastínicos de trayecto y calibre normal. Arteria pulmonar mide 2.6 cm. Corazón de tamaño normal. No se observa linfonodos mediastínicos aumentados de tamaño.
IMPRESIÓN DIAGNÓSTICA: Nódulos pulmonares bilaterales, estables.